TC DE TÓRAX
HALLAZGOS: Árbol tráqueo bronquial principal permeable. Pequeño nódulo pulmonar ubicado en el segmento superior del lóbulo superior derecho, de 3 mm. Corazón de tamaño normal. Aorta y trayecto de calibre habitual. No se observa adenopatías mediastínicas. No se observa neumotórax ni derrame pleural.
IMPRESIÓN DIAGNÓSTICA: Pequeño nódulo pulmonar derecho de carácter inespecífico.